TC de tórax

Descripción de hallazgos:
Examen técnicamente adecuado con buena opacificación de la arteria pulmonar y sus ramas. No se observan defectos de llene endovascular en el árbol arterial pulmonar. Tronco de la arteria pulmonar mide 22 mm de diámetro. La relación VD/VI es menor de 1. Ambos valores en rango normal. Grandes vasos mediastínicos sin alteraciones. Ateromatosis cálcica en arco aórtico. Placa de ateroma en el origen de la arteria subclavia izquierda con estenosis a este nivel. Corazón de tamaño normal. Superficie pleural y pericardio sin alteraciones. Enfisema centrolobulillar distribuido difusamente. Árbol traqueo bronquial principal permeable. Cifosis dorsal con extensa calcificación de ligamentos longitudinal anterior.

Impresión:
Examen sin evidencias de tromboembolismo pulmonar o sobrecarga ventricular derecha. Enfisema centrolobulillar. Arterosclerosis aórtica. Estenosis de arteria subclavia izquierda en su origen. DISH.